Informe de TC de tórax

Hallazgos:
Aorta torácica de calibre aumentado en la aorta ascendente, con placas ateromatosas parcialmente calcificadas marginales en el aspecto posterior, arco aórtico y aorta descendente. Medidas de la aorta: Segmento Medida (mm) Anillo valvular aórtico 25 Porción sinusal 44 Unión sino-tubular 43 Aorta ascendente proximal 51 Aorta ascendente distal 42 Arco aórtico transverso 38 Arco aórtico distal 29 Istmo 33 Aorta descendente 32 Tronco de la arteria pulmonar de 25 mm de diámetro. Corazón de tamaño normal. Linfonodos mediastínicos de tamaño normal. Superficies pleurales y pericardio sin alteraciones. Árbol traqueo-bronquial principal permeable. Enfisema paraseptal y centroacinar leve en ambos ápices. Pulmones adecuadamente insuflados, sin imágenes de condensación. Nódulos adosados a la pleura de 5 mm en el segmento apical del lóbulo superior derecho (imagen 41), y en la unión del segmento anterior y posterior del mismo lóbulo (imagen 73), sin cambios. Nódulo calcificado de 2 mm en el segmento basal lateral del lóbulo inferior derecho (imagen 186). Esqueleto torácico sin lesiones.

Impresión diagnóstica:
Aneurisma de la aorta ascendente sin cambios significativos en su diámetro con respecto a estudio previo y sin evidencias de complicación. Ateromatosis aórtica leve. Enfisema pulmonar leve.